Hallazgos:
Vía aérea principal permeable. No se observa focos de condensación ni nódulos pulmonares de carácter sospechoso. No se identifica derrame pleural. Superficie pleural lisa. Grandes vasos mediastínicos de calibre normal. No se observa adenopatías. Corazón de tamaño normal. No se observa derrame pericárdico. Esqueleto torácico sin lesiones infiltrativas.

Impresión:
Sin evidencias de diseminación secundaria.